INFORME DE TC DE TÓRAX

HALLAZGOS:
Tráquea y bronquios principales permeables. Secreción traqueal. No se observan imágenes de condensación. Dos pequeños nódulos adosados y menores de 3 mm, uno a la cisura izquierda (imagen 125) y otro en el segmento superior del lóbulo inferior izquierdo (imagen 139) en relación a una estructura vascular, que pueden corresponder a linfonodos intrapulmonares. Granuloma calcificado de 2 mm en del lóbulo inferior izquierdo, benigno. Fina banda parenquimatosa atelectásica en lóbulo superior derecho. Superficies pleurales y pericardio sin alteraciones. Corazón de tamaño normal. Calcificaciones en arterias coronarias. Grandes vasos mediastínicos de calibre y trayecto conservados. Aorta con placas de ateroma calcificadas, más prominentes en arco. Los vasos supraaórticos también presentan placas calcificadas. No se identifican adenopatías mediastínicas ni axilares. Linfonodo paracardíaco derecho de 6 mm. Nódulo tiroideo izquierdo hipodenso de 10 mm. No se identifican lesiones óseas infiltrativas evidentes. Secuelas de fracturas costales consolidadas de la 3ª, 4º y 5ª costilla izquierdas. Cambios degenerativos de la columna dorsal. Hernia hiatal por deslizamiento. Calcificaciones en glándula mamaria izquierda, algunas en anillo.

IMPRESIÓN:
Adenopatía paracardíaca derecha de naturaleza indeterminada. Ateromatosis aortocoronaria y de vasos supraaórticos. Hernia hiatal. Nódulo tiroideo izquierdo.